Tomografía computada de tórax
Hallazgos: Tráquea y bronquios principales permeables, de calibre normal. Pulmones adecuadamente insuflados. Sin condensación, vidrio esmerilado, nódulos, derrame pleural ni neumotórax. No se observa linfonodos mediastínicos mayores de 10 mm. Corazón de tamaño normal. Sin derrame pericárdico. Grandes vasos mediastínicos de trayecto y calibre normal. Calcificaciones parietales aórticas. Esqueleto torácico sin lesiones infiltrativas ni traumáticas evidentes. Cambios degenerativos cervico-dorsales.
Impresión: Estudio sin evidencias de neumonía. Ateromatosis aórtica.